Informe de TC de tórax
Hallazgos: Árbol tráqueo-bronquial principal permeable. No se observa foco de condensación. Nódulo calcificado benigno de 2 mm (imagen 253) en el segmento basal lateral del lóbulo inferior derecho, sin cambios. Pequeño nódulo de 2mm (imagen 111) en el segmento medial del lóbulo medio, sin cambios. Superficies pleurales y pericárdica sin alteraciones. Corazón de tamaño normal. Grandes vasos mediastínicos de trayecto y calibre conservados, el tronco de la arteria pulmonar mide 21mm. Ateromatosis cálcica de arterias coronarias. No se observa linfonodos mediastínicos o hiliares aumentados de tamaño. Esqueleto torácico sin lesiones traumáticas ni infiltrativas evidentes. Alambres de esternotomía continuos y alineados.
Impresión diagnóstica: Examen sin evidencia de diseminación secundaria. No presenta cambios respecto a estudio previo.